TC DE TÓRAX
HALLAZGOS: Árbol traqueobronquial principal permeable. Corazón de tamaño conservado. No se observa derrame pericárdico. Tronco de la arteria pulmonar dentro de límites normales. No se observan linfonodos mediastínicos aumentados de tamaño. Aorta de trayecto y calibre habitual. En ambos lóbulos inferiores se observan algunas pequeñas bronquiectasias periféricas. No se identifican nódulos ni masas pulmonares. No se observa derrame pleural ni neumotórax. En relación al arco posterior y posterolateral de la octava costilla derecha, y del aspecto derecho del su correspondiente cuerpo vertebral, se observa una lesión lítica, expansiva, central, de borde esclerótico, sin reacción perióstica adyacente ni infiltración del tejido de partes blandas adyacentes. Se observan algunas imágenes lineales hipodensas compatibles con fracturas.
IMPRESIÓN: Lesión expansiva costal derecha y del hemicuerpo vertebral adyacente, que pudiese corresponder a una displasia fibrosa. Fracturas en hueso patológico. Pequeñas bronquiectasias periféricas en ambos lóbulos inferiores.